TOMOGRAFÍA COMPUTADA DE TÓRAX

HALLAZGOS:
Árbol traqueo-bronquial principal permeable. Imágenes en vidrio esmerilado parcialmente confluente en los segmentos apicales anteriores de ambos lóbulos superiores, a derecha asocian imágenes de relleno alveolar. trazas de enfisema paraseptal bilateral. Corazón de tamaño normal. Grandes vasos mediastínicos de trayecto y calibre normales. No se observan linfonodos mediastínicos aumentados de tamaño. Esqueleto torácico sin lesiones traumáticas sugerentes de fractura.

IMPRESIÓN:
Opacidades en vidrio esmerilado en ambos segmentos apicales de lóbulos superiores en contexto de contusión - hemorragia alveolar.